TC de tórax
Hallazgos: Arbol traqueo bronquial principal permeable. Se observa un mayor compromiso en comparacion al estudio previo, caracterizado por aumento del patron en vidrio esmerilado y reticular, asociado a bronquiectasias por tracción, con gradiente apico basal, levemente mayor a derecha. No se observa panalizacion. No se observan nodulos pulmonares mayores a 3mm. Tronco de la arteria pulmonar mide 32 mm. Restos de los vasos mediastinicos de calibre normal. Calcificaciones parietales aorticas. Corazon de tamaño normal. Pericardio sin alteraciones. Peristen linfonodos mediastínicos aumentados de tamaño. Aplastamiento parcial de cuerpo vertebral de T4 en su plataforma superior. Hernia hiatal. Bocio.
Impresión: Enfermedad pulmonar difusa fibrosa, con signos de progresión al comparar con estudio previo. Leve aumento de calibre del tronco de la arteria pulmonar. Nodulo tiroideo sin cambios. Ateromatosis calcica aórtica.